Informe de TC de tórax

Hallazgos:
Árbol traqueo-bronquial principal permeable. Focos de condensación en el lóbulo superior derecho, de predominio en el segmento apical y posterior y en menor cuantía hacia los segmentos basales izquierdos, asociado a opacidades en vidrio esmerilado adyacentes parcialmente confluentes y engrosamiento de las paredes bronquiales Leve a moderado derrame pleural bilateral, mayor derecha. Leve derrame pericárdico. Corazón aumentado de tamaño con crecimiento de las aurículas. Aumento grosor de la pared del VI. Calcificaciones en el plano valvular aórtico y extensas calcificaciones en arterias coronarias. Grandes vasos mediastínicos de trayecto y calibre normales. Tronco de la arteria pulmonar mide 26 mm en su eje transverso. Extensa ateromatosis cálcica aórtica y de los vasos supraaórticos. Esqueleto torácico sin evidencia lesión ósea traumática.

Impresión:
Focos de condensación y opacidades en vidrio esmerilado en el segmento apical y posterior del lóbulo superior derecho y en menor cuantía de los segmentos basales izquierdos. Edema intersticial. Los hallazgos pueden estar en el contexto de cuadro infeccioso. Considerar edema pulmonar en el diagnóstico diferencial. Leve a moderado derrame pleural bilateral, mayor a derecha. Cardiomegalia e hipertrofia ventricular izquierda. Ateromatosis aortocoronaria. Ateromatosis cálcica aórtica y de los vasos supraaórticos.